Informe de TC de tórax

Hallazgos:
Examen técnicamente adecuado, con buena opacificación de la arteria pulmonar y sus ramas. No se observan defectos de llene en el árbol arterial pulmonar compatibles con trombos. Tronco de la arteria pulmonar de 23 mm de diámetro. Cámaras cardiacas de tamaño conservado, con relación VD/VI < 1. Grandes vasos mediastínicos sin alteraciones, con multiples placas calcicas parietales. Dilatación focal del arco aórtico, ya descrita en examen previo, alcanza un diámetro máximo 40 mm, sin cambios. No se observan linfonodos mediastínicos aumentados de tamaño. Árbol traqueo-bronquial principal permeable. Pulmones adecuadamente insuflados, sin imágenes de condensación. Bandas atelectásicas bi basales Fracturas costales izquierdas consolidadas.

Impresión:
Examen sin evidencias de tromboembolismo pulmonar. Dilatación focal en el arco aórtico, sin cambios. Ateromatosis cálcica aórtica.